INFORME DE TC DE TÓRAX
HALLAZGOS: Árbol tráqueo bronquial principal permeable. Saliente de perfil en relación al aspecto anterior de la pared de la tráquea superior y aumento de la atenuación del tejido adiposo adyacente, posiblemente secuelas de traqueostomía, sin cambios. Bronquiectasias y bronquiolectasias por tracción asociadas a la presencia de opacidades con patrón reticular e imágenes en vidrio esmerilado de distribución predominantemente peribronco-vascular, sin claro gradiente cráneo caudal ni áreas de panalización. No se observan focos de condensación. Pequeño nódulo calcificado ubicado en el segmento anterior del lóbulo superior derecho, de 3 mm. (imagen 123), sin cambios. Corazón de tamaño normal. Mínima Ateromatosis coronaria. No se observa derrame pleural. Pericardio sin alteraciones. Tronco de la arteria pulmonar mide 39 mm., sin cambios. Dilatación fusiforme de la aorta ascendente, mide hasta 47 mm. de diámetro, sin cambios significativos respecto a estudio previo. Ateromatosis cálcica del cayado. Linfonodos periesofágicos algo prominentes de hasta 8 mm., sin cambios. Esclero-torácico sin lesiones traumáticas ni infiltrativas evidentes.
IMPRESIÓN DIAGNÓSTICA: Enfermedad intersticial difusa, con patrón inconsistente con UIP, sin cambios significativos. En el diagnóstico diferencial se sugiere considerar una alveolitis extrínseca alérgica. Dilatación del tronco de la arteria pulmonar sugerente de hipertensión pulmonar. Ateromatosis cálcica aorto-coronaria.